TC DE TÓRAX

DESCRIPCIÓN DE HALLAZGOS:
Examen técnicamente adecuado, con buena opacificación de la arteria pulmonar y sus ramas. Defectos de llene luminales centrales en las arterias para los segmentos basal anterior y basal medial del lóbulo inferior derecho, que se extienden hacia los segmentos proximales de sus ramas subsegmentarias, compatibles con trombosis de aspecto agudo. No se observan otros defectos de llene en el árbol arterial pulmonar. Tronco de la arteria pulmonar de 22 mm de diámetro. Cámaras cardiacas con relación VD/VI < 1. Pericardio sin alteraciones. Grandes vasos mediastínicos sin alteraciones. No se observan linfonodos mediastínicos aumentados de tamaño. Moderado derrame pleural izquierdo. No se observa derrame pleural derecho. Vía aérea principal permeable. Atelectasias subsegmentarias basales izquierdas. No se identifican focos de condensación ni nódulos pulmonares sospechosos. Esqueleto torácico sin lesiones traumáticas ni infiltrativas evidentes. Cambios degenerativos intervertebrales dorsolumbares multisegmentarios.

IMPRESIÓN:
Compatible con tromboembolismo pulmonar de aspecto agudo de las ramas para los segmentos basal anterior y basal medial del lóbulo inferior derecho, sin signos de sobrecarga ventricular. Moderado derrame pleural izquierdo. Atelectasias subsegmentarias basales izquierdas.